Informe de TC de tórax

Hallazgos:
Árbol tráqueo-bronquial principal permeable. Grandes vasos mediastínicos de trayecto y calibre normal. No identifico nodulos pulmonares. No se observa derrame pleural. Adenopatías retrocrurales y paraaorticas inferiores izquierdas, la mayor de aproximadamente Corazón de tamaño normal.

Impresión diagnóstica:
Adenopatías retrocrurales y paraaorticas.